INFORME DE TC DE TÓRAX

HALLAZGOS:
Vía aérea principal permeable. No se observa imágenes de condensación. Leve enfisema paraseptal y centrolobulillar bilateral. Algunas imágenes quísticas pulmonares aisladas, la mayor de 11 mm en segmento anterior del lóbulo superior izquierdo. No se observa derrame pleural ni neumotórax. Grandes vasos mediastínicos de trayecto y calibre normales, con algunas placas de ateroma paritales calcificadas aórticas. Corazón de tamaño normal. Linfonodo periesofágico de 10 mm. Imagen quística renal derecha de 45 mm.

IMPRESIÓN DIAGNÓSTICA:
Enfisema pulmonar leve. Ateromatosis cálcica aórtica. Linfonodo periesofágico levemente aumentado de tamaño.